HALLAZGOS: Árbol tráqueo-bronquial principal permeable. Engrosamiento parietal bronquial bilateral. Pulmones sin imágenes de condensación. Nódulos parenquimatosos calcificados bilaterales menores de 4 mm, benignos. Banda atelectásica lingular. No se observa derrame pleural. Grandes vasos mediastínicos de trayecto y calibre normales. Corazón de tamaño normal. Válvula mitral protésica. Calcificaciones en arterias coronarias. No se observan linfonodos mediastínicos aumentados de tamaño. Alambres de cerclaje esternales continuos.
IMPRESIÓN: Ateromatosis de arterias coronaries.